Hallazgos:
Árbol tráqueo-bronquial principal permeable. Grandes vasos mediastínicos de trayecto y calibre normal. Placas de ateroma calcificadas parietales aórticas. Pulmones sin imágenes de condensación. Nódulos pulmonares bilaterales (entre 6 y 10), miden entre 2 y 6 mm, , el mayor en el segmento basal superior del lóbulo inferior izquierdo, de distribución aleatoria, la mayoría subpleurales. Bandas atelectásicas bibasales. No se observa derrame pleural. No se observa linfonodos mediastínicos aumentados de tamaño. Corazón de tamaño normal. Sin lesiones óseas de aspecto agresivo.

Impresión:
Pequeños nódulos pulmonares bilaterales, de naturaleza indeterminada. Ateromatosis aórtica.